TOMOGRAFÍA COMPUTADA DE TÓRAX
DESCRIPCIÓN DE HALLAZGOS: Árbol traqueo-bronquial principal permeable. No se observa focos de condensación. Nódulo sólido de 5 mm en el segmento posterior de del lóbulo inferior derecho (imagen 246). Atelectasias bibasales con dilatación bronquial subsegmentario basal anterior del lóbulo inferior derecho. Superficie pleural y pericárdica sin alteraciones. Corazón de tamaño normal. Grandes vasos mediastínicos de trayecto y calibre normal. El tronco de la arteria pulmonar mide 22 mm. No se observan linfonodos mediastínicos mayores de 10 mm. En el esqueleto torácico no se observan lesiones traumáticas ni destructivas. Cambios degenerativos en columna dorsal.
IMPRESIÓN DIAGNÓSTICA: Examen sin signos de foco infeccioso pulmonar.